Hallazgos: Examen técnicamente adecuado, con buena opacificación de la arteria pulmonar y sus ramas. No se observan defectos de llene en el árbol arterial pulmonar compatibles con trombos. Tronco de la arteria pulmonar de 26 mm de diámetro. Cámaras cardiacas de tamaño conservado, con relación VD/VI < 1. Leve derrame pericárdico. Ateromatosis mixta aórtica y de vasos supraaórticos. Extensas calcificaciones en vasos coronarios. Lesión de aspecto neoplásico en hilio pulmonar derecho que mide 50 x 40 x 59 mm en sus ejes axiales y cefalocaudal respectivamente, que envuelve, estenosa e infiltra el bronquio fuente derecho y sus ramas lobares. Contacta el esófago, la vena pulmonar inferior derecha y parcialmente la rama derecha de la arteria pulmonar, engloba las ramas lobares superior, media e inferior y determina estenosis de algunos vasos segmentarios de los lóbulos superior e inferior derechos sin llegar a amputarlos. Se asocia la presencia de numerosas adenopatías y conglomerados adenopáticos en mediastino, los de mayor tamaño un conglomerado subcarinal de 28 x 27 mm y otro paratraqueal inferior de 30 x 19 mm, múltiples adenopatías paratraqueales superiores e inferiores bilaterales, subcarinales e hiliares bilaterales. También se observan pequeñas adenopatías en cadena mamaria interna derecha. Con el uso de contraste, esta lesión descrita, al igual que los conglomerados y adenopatías, presentan un realce heterogéneo, con áreas hipodensas centrales sugerentes de necrosis. Múltiples nódulos pulmonares bilaterales en distribución aleatoria y que miden hasta 30mm, la mayoría de los de mayor tamaño se localizan en segmento posterior del lóbulo inferior derecho y en lóbulo medio. Engrosamiento septal irregular y nodular en el lóbulo inferior derecho. Áreas de opacidad de vidrio esmerilado asociado a engrosamiento septal en el segmento posterior del lóbulo superior derecho. Discreto retículo subpleural en todos los lóbulos pulmonares. Derrame pleural derecho de densidad líquida. Engrosamiento nodular pleural de 21 mm hacia el aspecto posterior del lóbulo superior derecho. Esqueleto torácico sin lesiones agresivas evidentes. Nódulo hipodenso de 11 mm en lóbulo tiroideo derecho. No se identifica el lóbulo izquierdo. En segmentos visibles del abdomen se observan múltiples lesiones hipovasculares hepáticas con realce periférico, con el aspecto de metástasis, la de mayor tamaño de 25 mm en segmento VI . Quistes pancreáticos y calcificaciones, sin cambios.
Impresión: Examen sin evidencias de tromboembolismo pulmonar. Masa hiliar derecha de aspecto neoplásico con signos de compromiso infiltrativo bronquial y vascular, que puede corresponder a una neoplasia pulmonar primaria. Nódulos pulmonares bilaterales y múltiples conglomerados de adenopatías mediastínicas aspecto secundario y signos de linfangitis carcinomatosa. El foco de opacidad en vidrio esmerilado del lóbulo superior derecho, también puede estar en contexto de compromiso neoplásico secundario. Ateromatosis aortocoronaria y de vasos supraaórticos. Signos de enfermedad pulmonar intersticial, con patrón no compatible para UIP. Leve derrame pleural derecho, con engrosamiento nodular pleural, posiblemente secundario. Leve derrame pericárdico. Nódulo tiroideo derecho. Múltiples lesiones hepáticas de aspecto metastásico.